Hallazgos:
Vía aérea central permeable. Alteración de la densidad del parénquima pulmonar en forma difusa de predominio hacia la periferia y hacia las bases, mayor en el parénquima pulmonar izquierdo, con áreas mal definidas en vidrio esmerilado, fino reticulado y bronquilectasias por tracción. Pequeño nódulo subpleural de 6 mm en segmento superior del LII de aspecto cicatricial. No se observan imágenes de condensación. No se observa derrame pleural. Grandes vasos mediastínicos de trayecto y calibre normal. Linfonodos mediastínicos de aspecto reactivo. Corazón de tamaño normal.

Impresión:
Enfermedad intersticial pulmonar fibrosa asociada a colagenopatía, con predominio de vidrio esmerilado, posiblemente corresponde a NSIP.